INFORME DE TC DE TÓRAX
HALLAZGOS: Se logra adecuado contraste a nivel de arteria pulmonar y ramas segmentarias. Defecto de llene en la bifurcación de las ramas segmentarias basales del LII, compatible con trombo. Tronco de la arteria pulmonar de calibre normal. Cámaras cardiacas de tamaño normal, sin desviación de septo y con relación VD/VI menor a 1. Árbol tráqueo-bronquial principal permeable. Tubo endotraqueal en posición adecuada. Linea venosa en vena cava superior. Aorta de calibre y trayecto normal, con pequeña placa calcificada a nivel del arco. Defecto de llene en vena yugular derecha, compatible con trombo. Atelectasias subsegmentarias en ambos pulmones. Opacidades en vidrio esmerilado parchadas bilaterales, de aspecto inespecifico. No se observa derrame pleural. No se observa linfonodos mediastínicos aumentados de tamaño. Sonda enteral avanzada hasta abdomen
IMPRESIÓN: TEP segmentaria sin evidencia de sobrecarga del V D. Trombo en vena yugular derecha. Opacidades pulmonares en vidrio esmerilado inespecificas ¿edema? ¿infección?